Tomografía computada de tórax
Hallazgos: Vía aérea principal permeable. No se observa focos de condensación ni nódulos pulmonares. Banda parenquimatosa en lóbulo medio. No se observa derrame pleural ni nódulos pleurales. Grandes vasos del mediastino permeables. Placas de ateroma calcificadas parietales aórticas. Corazón de tamaño normal. No se observa derrame pericárdico. Pequeños nódulos tiroideos hipodensos. No se observa adenopatías. Esqueleto torácico sin lesiones infiltrativas. Costilla cervical bilateral, de mayor tamaño a izquierda.
Impresión: Sin evidencias de diseminación secundaria. Ateromatosis aórtica.